TC de tórax

Descripción de hallazgos:
Tráquea y bronquios principales permeables. Estructuras vasculares mediastínicas de trayecto y calibre normales. No se observa linfonodos mediastínicos aumentados de tamaño. Focos de condensación bilaterales, algunos centrales de distribución peribroncovascular y otros periféricos, con broncograma aéreo. No se observa cavitación. No se observa derrame pleural. Corazón de tamaño normal. Pericardio fino. Acentuada escoliosis dorsolumbar

Impresión diagnóstica:
Imagen compatible con neumonía multifocal.